Informe de TC de tórax

Hallazgos:
Árbol tráqueo-bronquial principal permeable. No se observa imágenes de condensación. Nódulo pulmonar sólido de 4 mm en el segmento basal anterior derecho (imagen 238). Nódulo 4 mm en el lóbulo inferior izquierdo (imagen 198). Nódulo de 3 mm en la língula (imagen 121). Superficies pleurales y pericardio sin alteraciones. Corazón de tamaño normal. Grandes vasos mediastínicos de trayecto y calibre normales. No se observan linfonodos mediastínicos aumentados de tamaño. Esqueleto torácico sin lesiones de aspecto destructivo.

Impresión:
Pequeños nódulos pulmonares inespecíficos.